Tomografía computada de tórax
Hallazgos: Tráquea y bronquios principales permeables, de calibre normal. Tubo traqueal bien posicionado, con extremo distal a 40 mm de la carina. Peristen de similar tamaño pero menor densidad los focos en vidrio esmerilado y condensaciones panlobares, con mayor compromiso en lóbulos inferiores. Se asocia a bronquiectasias, disminución de volumen y bandas parenquimatosas de aspecto fibroso. Atelectasias parciales del lóbulo medio y língula, sin cambios. No ha aparecido derrame pleural ni neumotórax. No se observa linfonodos mediastínicos mayores de 10 mm. Corazón de tamaño normal. Sin derrame pericárdico. Similar dilatación del tronco de la arteria pulmonar, de hasta 32 mm. Ateromatosis aortica y de vasos coronarios. Esqueleto torácico sin lesiones agresivas. Secuelas de fracturas en costillas 2,3,4,5 derechas y 8,9,10,11 izquierdas, sin cambios. Espondilosis. Sonda enteral con extremo distal en antro gástrico. Catéteres venosos centrales subclavios derecho e izquierdo con extremos distales en vena cava superior y vena braquiocefálica izquierda, respectivamente. Incidentalmente se identifica imágenes lineales con densidad de cálcio dentro de la vesícula sugerente de colelitiasis.
Impresión: Distress respiratorio secundario a neumonia covid en etapa fibrosa. Menor densidad de las opacidades en vidrio esmerilado y condensaciones panlobares. Atelectasias parciales del lóbulo medio y língula sin cambios. Colelitiasis. Resto del estudio sin variaciones significativas.